Informe de TC de tórax
Hallazgos: Árbol traqueo-bronquial principal permeable. Múltiples focos de opacidad en vidrio esmerilado de morfología redondeada y de distribución perihiliar y periférica, que comprometen todos los lóbulos pulmonares, con mayor compromiso en lóbulo superior derecho e inferior izquierdo. No se observan nódulos pulmonares de aspecto sospechoso. Superficies pleurales y pericardio sin alteraciones. Corazón de tamaño normal. Grandes vasos mediastínicos de trayecto de calibre normal. No se observan linfonodos mediastínicos mayores de 10 mm. No se identifican lesiones óseas de aspecto agresivo. En los segmentos visibles de abdomen se identifica disminución difusa de la densidad hepática.
Impresión diagnóstica: Neumonía multifocal con patrón sugerente de COVID 19. Esteatosis hepática.